TC DE TÓRAX

DESCRIPCIÓN DE HALLAZGOS:
Se observan focos de relleno alveolar, algunos de configuración nodular y con atenuación en vidrio esmerilado en el parénquima adyacente . El compromiso es mayor en ambos lóbulos superiores. También se observa un foco parcialmente nodular periférico en el lóbulo medio. Derrame pleural bilateral sin variaciones significativas, con respecto a TAC previo. El árbol tráqueo-bronquial principal se observa permeable. Cámaras cardíacas sin cambios. No se observa derrame pericárdico.

IMPRESIÓN DIAGNÓSTICA:
Neumonia multifocal. El aspecto es compatible con una aspergilosis invasiva.